Hallazgos:
Árbol tráqueo-bronquial principal permeable. Campos pulmonares sin imágenes de condensación. Pequeño nódulo de 2 mm en el segmento apical del LSD (imagen 20), inespecífico. Grandes vasos mediastínicos de trayecto y calibre normal. No se observa linfonodos mediastínicos aumentados de tamaño. No se observa derrame pleural. Corazón de tamaño normal. Tiroides aumentada de tamaño, con pequeños nódulos hipodensos bilaterales. Esqueleto torácico sin evidencia de lesiones destructivas.

Impresión:
Bocio y pequeños nódulos tiroideos.